Informe de TC de tórax
Hallazgos: Importante artefacto de movimiento, que limita la evaluación del examen. Árbol traqueo-bronquial principal permeable. Engrosamiento bronquial bibasal, mayor izquierda. Vidrio esmerilado difuso, de distribución predominante difícil de interpretar dado artefacto, con compromiso algo más delimitado en el segmento anterior del LSI y posterior del LSD. Opacidades reticulares bilaterales, con panalización en el segmento apical del lóbulo superior derecho y segmento basal posterior del LII. No se observan focos de condensación. Superficies pleurales y pericardio sin alteraciones. Corazón de tamaño normal. Grandes vasos mediastínicos de trayecto y calibre normales. Ateromatosis aórtica. Catéter venoso yugular derecho con extremo distal en vena cava superior. Adenopatía paratraqueal inferior izquierda de 13 mm. Esqueleto torácico sin lesiones de aspecto agresivo. Cambios degenerativos cérvico dorsales, un aplastamiento de los cuerpos vertebrales de C5 y C6.q Cirrosis hepática asociada a leve ascitis.
Impresión diagnóstica: Examen limitado, en éstas condiciones los hallazgos son indeterminados para neumonía COVID 19. Signos de enfermedad pulmonar difusa, con patrón indeterminado para UIP. Adenopatía paratraqueal izquierda. Ateromatosis aórtica. Cirrosis hepática asociada a ascitis.